Tomografía computada de tórax

Hallazgos:
Árbol traqueobronquial principal permeable. Discreto engrosamiento de la pared de los bronquios centrales. Pulmones sin focos de condensación ni nódulos sospechosos. Bandas atelectásicas en lóbulo inferior derecho y língula. No se observa derrame pleural ni neumotórax. Grandes vasos mediastínicos de calibre y trayecto conservados. Extensas placas de ateroma calcificadas aórticas, con compromiso del arco y, en menor medida, de la porción ascendente. Calcificación de troncos supraaórticos. Corazón de tamaño normal, lateralizado a derecha. Extensas calcificaciones en arterias coronarias. No se observan linfonodos mediastínicos ni hiliares mayores a 10 mm. Fracturas costales bilaterales de aspecto antiguo.

Impresión:
Ateromatosis cálcica aórtica, de troncos supraaórticos y de arterias coronarias.